TC DE TÓRAX
HALLAZGOS: Árbol traqueo-bronquial principal permeable. Pulmones sin imágenes de condensación ni nódulos mayores de 5 mm. Pequeño nódulo pulmonar calcificado en el segmento superior del LID, benigno. Superficies pleurales y pericardio sin alteraciones. Grandes vasos mediastínicos de trayecto normales. Defectos de llene centrales de las ramas de la arteria pulmonar lobar inferior derecha y segmentarias derechas para el lóbulo medio y para los segmentos basales posterior, lateral y medial del LID, así como ramas subsegmentarias del LII. El tronco de la arteria pulmonar mide 23 mm de diámetro. Placas parcialmente calcificadas en el arco aórtico y aorta descendente, algunas de ellas de superficie irregular en el arco. Corazón de tamaño normal, con relación VD/VI < 1. Algunos linfonodos mediastínicos paraaórticos, paratraqueales derechos, subcarinales e hiliares derechos de hasta 10 mm. Esqueleto torácico sin lesiones traumáticas ni infiltrativas evidentes.
IMPRESIÓN: Tromboembolismo pulmonar bilateral de aspecto agudo, sin elementos de sobrecarga de cavidades derechas. Pequeñas adenopatías mediastínicas e hiliares derechas. Ateromatosis aórtica.